Hallazgos:
Árbol tráqueo-bronquial principal permeable. Grandes vasos mediastínicos de trayecto y calibre normal. Opacidades hipoventilatorias bilaterales. Pequeño quiste aislado en segmento apicoposterior lóbulo superior izquierdo. No se observa derrame pleural. No se observa linfonodos mediastínicos aumentados de tamaño. Dos nódulos paratraqueales superiores derechos de 15 y 12 mm. que captan intensamente el medio de contraste. Corazón aumentado de tamaño a expensas de las cavidades izquierdas. Calcificaciones parietales a nivel del arco aórtico y de válvulas mitral y aórtica. Tiroidectomía derecha.

Impresión:
Nódulos paratraqueales superiores derechos que pueden corresponder a glándulas paratiroides aumentadas de tamaño Cardiomegalia.